TC de tórax
Hallazgos: Árbol traqueo-bronquial principal permeable. Bronquiectasias focales en el segmento superior del lóbulo inferior derecho. Pulmones sin imágenes de condensación. Atelectasias parciales del lóbulo inferior derecho, língula y de segmentos basales inferiores a izquierda. No se observa nódulos pulmonares sospechosos. Algunos pequeños nódulos pulmonares bilaterales calcificados, benignos. Engrosamientos nodulares focales aislados de la pleura parietal del lóbulo superior izquierdo de hasta 12 mm. Derrame pleural bilateral, leve a derecha y moderado a izquierda, de mayor magnitud que en estudio previo de abdomen. Pericardio sin alteraciones. Corazón de tamaño normal. Grandes vasos mediastínicos de trayecto y calibre normales. Ateromatosis aórtica y coronaria. Adenopatías cervicales inferiores izquierdas, paratraqueales superiores e inferiores derechas y subcarinales de hasta 15 mm. Esqueleto torácico sin lesiones destructivas ni infiltrativas evidentes. Tiroides aumentada de tamaño, con algunos nódulos bilaterales hipodensos de hasta 15 mm. Pequeña hernia hiatal conteniendo líquido ascítico. Leve hidroureteronefrosis izquierda, con contenido denso en la pelvis renal izquierda, que puede corresponder a medio de contraste excretado del examen reciente. Severa ascitis, en algunas zonas con densidad mayor que el agua, lo que pudiera reflejar contenido hemático.
Impresión diagnóstica: Engrosamientos nodulares focales de la pleura parietal del lóbulo superior izquierdo. Derrame pleural bilateral, leve a derecha y moderado a izquierda, de mayor magnitud que en examen previo. Atelectasia parcial del lóbulo inferior izquierdo. Adenopatías mediastínicas cervicales inferiores izquierdas. Ateromatosis aortocoronaria. Bocio nodular. Pequeña hernia hiatal. Leve hidroureteronefrosis izquierda. Severa ascitis.